TC de tórax

Descripción de hallazgos:
Árbol tráqueo-bronquial principal permeable. Leve engrosamiento de las paredes bronquiales, especialmente en los lóbulos inferiores, mayor a derecha. Nódulos centrolobulillares parcialmente definidos, algunos de ellos con aspecto de árbol en brote, en el segmento basal lateral y superior del LID. Pulmón izquierdo de menor volumen. Leve a moderado derrame pleural bilateral, mayor a izquierda, donde se aprecia un componente cisural. Además existe un tenue realce de la pleura parietal en el lado izquierdo. Atelectasia parcial del LII y de la língula, adyacente al derrame pleural. Grandes vasos mediastínicos de calibre normal. Aorta elongada y con calcificaciones parietales. Corazón de tamaño normal. Clips quirúrgicos en relación a las arterias coronarias y mediastínicos. Alambres de esternotomía indemnes y continuos. Linfonodo paratraqueal izquierdo aumentado de tamaño, mide 13 mm. Esqueleto torácico sin lesiones destructivas. Cambios degenerativos dorsales. Fracturas costales izquierdas con signos de consolidación en evolución. Cambios post quirúrgicos esofágicos.

Impresión diagnóstica:
Derrame pleural bilateral leve a moderado, mayor a izquierda, sin evidentes cambios inflamatorios. Atelectasia parcial del lóbulo inferior izquierdo y língula. Signos inflamatorios bronquiales en lóbulos inferiores y de bronquiolitis infecciosa en el lóbulo inferior derecho. Cambios post quirúrgicos de revascularización coronaria. Ateromatosis aórtica.